Tomografía computada de tórax

Hallazgos:
Examen técnicamente adecuado, con buena opacificación de la arteria pulmonar y sus ramas. No se observan defectos de llene en el árbol arterial pulmonar compatibles con trombos. Tronco de la arteria pulmonar de 19 mm de diámetro. Cámaras cardiacas de tamaño conservado, con relación VD/VI < 1. Grandes vasos mediastínicos sin alteraciones. Conglomerado adenopatico paratraqueal inferiores y superiores derecha de 36 mm de diámetro menor que genera disminución de calibre >50 % de la tráquea distal y bronquio fuente derecho. Adenopatías mediastinicas hilares derecha de hasta 30 mm, prevasculares y subcarinales de hasta 25 mm. Adenopatía supraclavicular derecha de 29 mm. Superficies pleurales y pericardio sin alteraciones. Pulmones insuflados. Enfisema paraseptal en lóbulos superiores bilaterales y algunos centrolobulillar de predominio en ambos lobulos inferiores. En el lóbulo superior derecho en el segmento posterior ,se identifica una masa , de contornos irregulares ,con densidad de partes blandas, mide 41 x 41 x 39 mm en sus diámetros , la cual amputa los bronquio para el segmento posterior del LSD y contacta ampliamente la pleura adyacente. Contenido de mucus en ramas segmentarias lateral, posterior, superior y medial del LID. No se identifica neumotórax ni foco de condensación. reservorio de quimioterapia en región pectoral izquierda con catéter con extremo en insinuado en el extremo distal de la vena innominada izquierda Tenue placas ateroma calcificado en aorta abdominal Bazos accesorios de hasta 10 mm de diámetro

Impresión:
Examen sin evidencias de tromboembolismo pulmonar. Masa pulmonar en LSD de aspecto neoplasico asociado adenopatías mediastincas y supraclaviculares ipsilaterales, que determinan estenosis de tráquea y bronquio fuente derecho y broncocele de ramas del lóbulo inferior derecho. Comparar con exámenes previos no disponibles. Enfisema paraseptal.